TC de tórax

Hallazgos:
Vía aérea principal permeable. No se observa focos de condensación. Pequeños nódulos pulmonares bilaterales, el mayor de 4 mm en segmento basal anteromedial del lóbulo inferior izquierdo, sin variaciones significativas respecto a estudio previo. No han aparecido nuevos nódulos. No se observa derrame pleural. Grandes vasos mediastínicos de calibre y trayecto conservados. Catéter de reservorio en pared torácica anterior izquierda con extremo en vena cava superior. Corazón de tamaño normal. Algunos linfonodos mediastínicos menores de 10 mm.

Impresión diagnóstica:
Pequeños nódulos pulmonares bilaterales sin cambios respecto a estudio previo.